TC de tórax
Hallazgos: Árbol traqueo-bronquial principal permeable. Leve engrosamiento de las paredes bronquiales. Pulmones regularmente insuflados. Condensación y atelectasia de los segmentos basales de ambos lóbulos inferiores. Focos de condensación comprometiendo lóbulo medio, principalmente su segmento medial. Bandas atelectásicas en el lóbulo superior izquierdo. Algunas opacidades en vidrio esmerilado, en la periferia de los segmentos apical del lóbulo superior derecho y apico-posterior del lóbulo superior izquierdo. No se observa nódulos mayores a 4 mm. Leve derrame pleural bilateral, mayor a izquierda. Corazón de tamaño normal. Pericardio sin alteraciones. Grandes vasos mediastínicos de trayecto y calibre normales. No se observa linfonodos mediastínicos aumentados de tamaño. Fractura consolidada del séptimo arco costal derecho.
Impresión diagnóstica: Condensación y atelectasia de los segmentos basales de ambos lóbulos inferiores, y lóbulo medio. Algunas opacidades en vidrio esmerilado, en ápices pulmonares, probablemente de naturaleza inflamatoria. Leve derrame pleural bilateral, mayor a izquierda.